Informe de TC de tórax

Hallazgos:
Examen técnicamente adecuado, con buena opacificación de la arteria pulmonar y sus ramas. No se observan defectos de llene en el árbol arterial pulmonar compatibles con trombos. Tronco de la arteria pulmonar de 23 mm de diámetro. Cámaras cardíacas de tamaño conservado, con relación VD/VI < 1. Grandes vasos mediastínicos permeables, de calibre normal. No se observan linfonodos mediastínicos mayores de 10 mm. No se identifica derrame pleural ni pericárdico. Vía aérea principal permeable. Leve engrosamiento bronquial. Atenuación en mosaico del parénquima pulmonar de forma bilateral, con menor calibre de vasos en las áreas de menor atenuación. No se observan imágenes de condensación ni nódulos sospechosos. Atelectasias subsegmentarias basales bilaterales, mayor a derecha. Fractura del aspecto lateral del 6° arco costal derecho y de la 11° costilla ipsilateral. No se identifican lesiones óseas de aspecto infiltrativo. Catéter venoso yugular derecho, con extremo distal en vena cava superior. Sonda de alimentación enteral, con extremo distal en tercio medio del esófago.

Impresión:
Signos de enfermedad de la vía aérea pequeña. Fractura reciente de la 6° y 11° costillas derechas.